Informe de TC de tórax
Descripción de hallazgos: Arbol tráqueo bronquial principal permeable. Imágenes de enfisema centro-lobulillar. Extenso foco de condensación en el lóbulo inferior izquierdo con zonas hipondensas en su espesor. Pequeño foco de condensación en el lóbulo superior derecho. Derrame pleural bilateral de leve a moderada cuantía. No se observa realce ni engrosamiento de las hojas pleurales. No se observa linfonodos mediastínicos mayores de 10 mm. en el eje menor. Cámaras cardíacas de tamaño normal.
Impresión: Neumonía bilobar. Derrame pleural bilateral de escasa cuantía